Hallazgos:
Corazón y vasos del mediastino de calibre y trayecto normal. No observo adenopatías mediastínicas iliacas ni supraclaviculares. Vía aérea central de calibre normal. No hay nódulos o masas pulmonares. No observo derrame pleural ni pericárdico, ni se demostró lesiones óseas sospechosas.

Impresión:
Sin evidencias de lesión neoplásica torácica.